TC de tórax

Hallazgos:
Árbol tráqueo-bronquial principal permeable. Grandes vasos mediastínicos de trayecto y calibre normal. En el lóbulo superior derecho se observa tres nódulos supbleurales, entre 2 y 3 mm de diámetro. En el lobulo medio se observa tres nódulos pulmonares de 2 mm de diámetro, todos supbleurales. En el lóbulo inferior derecho se observa dos nódulos pulmonares de 2 mm de diámetro. En el lóbulo superior izquierdo se observa dos nódulos pulmonares de 2 y 3 mm de diámetro, uno de ellos subpleural. En el lobulo inferior izquierdo se observa un nódulo de 3 mm de diámetro. Pequeño engrosamiento focal inespecifico en el plano de la cisura menor a derecha. Linfonodos mediastínicos paratraqueales inferiores bilaterales y aortopulmonares, los mayores de aproximadamente 9 mm de diámetro en el eje menor. Corazón de tamaño normal.

Impresión:
Pequeños nódulos pulmonares bilaterales de naturaleza indeterminada. Aquellos supbleurales posiblemente corresponden a linfonodos intrapulmonares.